TOMOGRAFÍA COMPUTADA DE TÓRAX
DESCRIPCIÓN DE HALLAZGOS: Árbol traqueo-bronquial principal permeable. Como variante anatómica se observa presencia de un lóbulo de la vena ácigos. Pulmones adecuadamente insuflados, se observan algunos focos de opacidad nodular con atenuación en vidrio esmerilado, ubicados en segmentos basales izquierdos donde ademas destaca pequeña area de arbol en brote, segmento superior del lóbulo inferior derecho y región apical del lóbulo de ácigos. Nódulo pulmonar de 5,8 mm ubicado en segmento superior del LID y otro en LII. Superficies pleurales y pericardio sin alteraciones. Corazón de tamaño normal. Grandes vasos mediastínicos de trayecto y calibre normales. No se observan linfonodos mediastínicos aumentados de tamaño.
IMPRESIÓN: Muy pequeños focos de opacidad en vidrio esmerilado de escasa cuantia y un area en LII que pudiera representar bronquiolitis, correlacionar con antecedentes. Nódulos pulmonares bibasales de naturaleza indeterminada.